Tomografía computada de tórax
Hallazgos: Árbol traqueo-bronquial principal permeable. No se observa focos de condensación ni nódulos sospechosos. Finas bandas atelectásicas bibasales. Derrame pleural laminar derecho. Corazón de tamaño normal. No se observa derrame pericárdico. Grandes vasos mediastínicos de trayecto y calibre habituales. No se identifica adenopatías mediastínicas ni hiliares. Tampoco se observa lesiones óseas traumáticas ni destructivas.